TC de tórax

Hallazgos:
Árbol tráqueo bronquial principal permeable. Nódulo de 5 mm en el segmento anterior del lóbulo superior derecho, sin cambios. Otros pequeños nódulos menores de 3 mm, algunos calcificados sin variación respecto a estudio previo. No se observa focos de condensación. Atelectasia subsegmentaria basal posterior izquierda. Leve enfisema centrolobulillar y paraseptal. Superficies pleurales y pericardio sin alteraciones. Corazón de tamaño normal. Grandes vasos mediastínicos de calibre y trayecto habituales. Calcificaciones en arterias coronarias. No se observa linfonodos mediastínicos mayores de 10 mm. Esqueleto torácico sin lesiones infiltrativas.

Impresión:
Nódulo pulmonar derecho en control, sin cambios respecto a estudio previo. Enfisema pulmonar leve. Ateromatosis coronaria.